TC de tórax
Hallazgos: Vía aérea principal permeable. No se observan imágenes de condensación. No se observa derrame pleural. Grandes vasos mediastínico de calibre conservado, permeables, con algunas placa de ateroma parietales aórticas parcialmente calcificadas. Corazón de tamaño normal. Calcificaciones en arterias coronarias. Linfonodos mediastínicos de tamaño normal. Nódulo hipodenso tiroideo derecho de 21 mm. Numerosas lesiones osteoblásticas en esternón, clavículas, cintura escapular, costillas y vértebras torácicas.
Impresión: Lesiones osteoblásticas del esqueleto torácico según lo descrito, compatible con implantes secundarios. Ateromatosis cálcica aórtica y de arterias coronarias. Nódulo tiroideo derecho. INFORME PACIENTE PROTOCOLO SEGÚN RECIST LESIONES TARGET No hay. LESIONES NO TARGET Nº Órgano Subsitio 1 Hueso Costillas, clavículas, vértebras, escápula Presente Ä LESIONES NUEVAS Nº Órgano Subsitio Medidas (mm) 1 2 3